TOMOGRAFÍA COMPUTADA DE TÓRAX
HALLAZGOS: Árbol traqueo bronquial principal permeable. Bronquiectasias cilíndricas aisladas en ambos lóbulos inferiores. Pulmones adecuadamente insuflados. Enfisema centrolobulillar leve de distribución predominante en lobulos superiores. Enfisema paraseptal, de predominio en los segmentos basales posteriores de ambos lóbulos inferiores asociadas a escasas densidades reticulares. No se identifican imágenes de condensación ni nódulos pulmonares. Superficies pleurales y pericardio sin alteraciones. Corazón de tamaño normal. Grandes vasos mediastínicos de trayecto y calibre normales. No se observan linfonodos mediastínicos aumentados de tamaño. Cambios degenerativos en columna dorsal.
IMPRESIÓN: Leve enfisema centrolobulillar de distribución predominante en lobulos superiores. Enfisema paraseptal de predominio basal, con escasas imágenes de fibrosis sin caracteres de especificidad, posiblemente relacionado a tabaco. Bronquiectasias cilindricas en lobulos inferiores.